TC DE TÓRAX
HALLAZGOS: Áreas de enfisema paraseptal y centrolobulillar en ambos lóbulos superiores, lóbulo medio e inferior derecho. En el segmento anterior del lóbulo superior izquierdo existe una masa cavitada con nivel hidroaéreo que mide aproximadamente 7,4 x 4,4 x 6 cm en sus ejes anteroposterior, transverso y longitudinal, respectivamente. Esta masa invade el tejido adiposo mediastínico, contactando ampliamente con el arco aórtico. Nódulo subpleural de 7 mm. lingular inferior. Nódulo cavitado de 7 mm en el segmento ántero-medial del lóbulo inferior izquierdo. Nódulo de 4 mm en el segmento posterior del lóbulo inferior derecho. Nódulo de 6 mm en el segmento medial del lóbulo medio y otros dos nódulos de 4 mm en el segmento superior y basal medial del lóbulo inferior derecho. Linfonodos mediastínicos de hasta 8 mm paratraqueales bajos izquierdos y en la ventana aortopulmonar. No observo adenopatías hiliares. Algunos otros linfonodos mediastínicos calcificados. Arbol traqueobronquial principal permeable. Corazón de tamaño normal, sin derrame pericárdico. Grandes vasos del mediastino de calibre normal con calcificaciones parietales en la aorta torácica ascendente, arco aórtico, aorta descendente y aortas coronarias.
IMPRESIÓN: Masa de aspecto neoplásico del LSI con signos de invasión del mediastino. Nódulos pulmonares bilaterales. Enfisema pulmonar. Ateromatosis cálcica aórtica de las arterias coronarias.